HALLAZGOS: Aorta torácica de calibre y trayecto conservados en todos sus segmentos. Placas de ateroma calcificadas periféricas. Medidas de la aorta: Segmento Medida (mm) Anillo valvular aórtico 22 Porción sinusal 28 Unión sino-tubular 21 Aorta ascendente proximal 30 Aorta ascendente distal 32 Arco aórtico transverso 26 Arco aórtico distal 22 Istmo 17 Aorta descendente 20 Aorta infradiafragmática 16 Aorta a la altura del tronco celíaco 21 Aorta a la altura de la arteria mesentérica superior 18 Aorta a la altura de las arterias renales 16 Aorta infrarrenal 16 Tronco de la arteria pulmonar de 29 mm de diámetro. Corazón de tamaño normal. Pequeñas calcificaciones coronarias. Linfonodos mediastínicos de tamaño normal. Superficies pleurales y pericardio sin alteraciones. Árbol traqueo-bronquial principal permeable. Pulmones sin imágenes de condensación ni nódulos. Esqueleto torácico sin lesiones. Aneurisma parcialmente calcificados en ambas arterias renales, próximos al hilio renal, el mayor de ellos mide 13 mm a izquierda. Tiroides heterogénea con algunos nódulos hipodensos.
IMPRESIÓN DIAGNÓSTICA: Examen sin evidencia de síndrome aórtico agudo. Ateromatosis aórtica y coronaria. Aneurismas parcialmente calcificados de las arterias renales.